HALLAZGOS: Árbol traqueo-bronquial principal permeable. Algunas bronquiectasias centrales aisladas. No se observa focos de condensación. Imágenes lineales apicales derechas de aspecto cicatricial. Retículo subpleural del lóbulo medio y lóbulos inferiores asociado a bronquiolectasias por tracción. No se observa panal. Enfisema centrolobulillar y paraseptal bilateral. Pequeños nódulos calcificados centrolobulillares en el lóbulo superior derecho. Nódulos calcificados bilaterales, benignos. No se observa nódulos sospechosos. En el segmento lateral del lóbulo medio un foco de enfisema con calcificaciones gruesas comunicado con un bronquio subsegmentario dilatado adyacente. Engrosamiento septal bibasal. Leve derrame pleural bilateral y leve derrame pericárdico. Corazón de tamaño normal. Calcificación del anillo mitral. Grandes vasos mediastínicos de trayecto y calibre normales. Ateromatosis calcificada de aorta, vasos supraaórticos y arterias coronarias. No se observa linfonodos mediastínicos mayores de 10 mm. Esqueleto torácico sin lesiones traumáticas ni infiltrativas. Os acromiale derecho como variante anatómica.
IMPRESIÓN: Signos de enfermedad pulmonar intersticial con elementos de fibrosis, que puede estar en contexto de colagenopatía. Enfisema pulmonar. Leve derrame pleural bilateral y leve derrame pericardico. Ateromatosis cálcica aortica, vasos supra aórticos y arterias coronarias.